TC de tórax
Hallazgos: Árbol traqueo-bronquial principal permeable. Pulmones adecuadamente insuflados, sin imágenes de condensación. Mínimo enfisema centrolobulillar y engrosamiento septal en los segmentos mediales de los lóbulos inferiores, sin cambios. No han aparecido nuevos nódulos respecto a examen previo, persiste el nódulo en vidrio esmerilado de 6 mm en el segmento lateral del lóbulo medio (imagen 230) y uno cisural derecho de 2 mm (imagen 194). Superficies pleurales y pericardio sin alteraciones. Corazón de tamaño normal. Grandes vasos mediastínicos de trayecto y calibre normales. Placa de ateroma parcialmente calcificada en el arco aórtico. No se observan linfonodos mediastínicos mayor a 10 mm. El linfonodo hiliar derecho mide 8 mm, sin cambios. Esqueleto torácico sin lesiones traumáticas ni infiltrativas evidentes. Reservorio subcutáneo pectoral izquierdo con catéter con extremo distal en aurícula derecha.
Impresión diagnóstica: Nódulos pulmonares derechos sin cambios respecto a estudio previo.